Tomografía computada de tórax

Descripción de hallazgos:
Se observa persistencia de la lesión nodular en el segmento lingular superior der similares caracteristicas a examen previo (1,8 x 1 cm, de contornos espiculados, retráctil y con broncograma aéreo en su interior) Persisten de similares características las lesiones nodulares en vidrio esmerilado del lóbulo superior derecho de 8 mm y del segmento lateral del lóbulo medio de 3 mm. Cuatro imágenes nódulares de hasta 3 mm en lóbulo superior izquierdo que estaban presentes en estudio previo, y no han variado significativamente. Leve enfisema pulmonar. Superficies pleurales normales. Grandes vasos de configuración y calibre conservado. Corazón de tamaño normal. No se observan linfonodos hiliares o mediastínicos aumentados de tamaño. No se observan lesiones óseas. En cortes abdominales se ve asicitis perihepática.

Impresión:
Control de nódulo pulmonar izquierdo de aspecto neoplásico, de similares características a examen previo, considerar su estudio histologico. Pequeños nódulos pulmonares de naturaleza indeterminada, sin cambios respecto a examen previo.